TC de tórax

Hallazgos:
Tráquea y bronquios principales de calibre normal, permeables. Discreto engrosamiento de las paredes bronquiales, de predominio central. No se observan imágenes de condensación ni nódulos pulmonares sospechosos. Bandas parenquimatosas en el aspecto posterior de ambos lóbulos inferiores, posiblemente por decúbito. Tenue engrosamiento liso de los septos, mayor hacia las bases, hallazgo que puede traducir algún grado de congestión pulmonar. Superficies pleurales y pericardio sin alteraciones. Grandes vasos mediastínicos de calibre y trayecto normales. Corazón de tamaño normal. No se identifican linfonodos mediastínicos ni hiliares mayores de 10 mm. Adenopatías cervicales bajas de 11 mm. Linfonodos periesofagicos y paracardíaco derecho, de hasta 7 mm. Pequeño linfonodo en cadena mamaria interna derecha de 4 mm. Pequeña hernia hiatal por deslizamiento. Esqueleto torácico sin lesiones infiltrativas ni destructivas evidentes. Glándula tiroides aumentada de tamaño en forma difusa, con nódulos bilaterales de hasta 10 mm.

Impresión:
Discreto engrosamiento de las paredes bronquiales, que pudieran ser de origen inflamatorio infeccioso. Algunos signos de congestión pulmonar. Adenopatías cervicales bajas y algunos linfonodos intratorácicos, inespecíficos. Bocio multinodular.